Informe de TC de tórax
Descripción de hallazgos: Árbol traqueo-bronquial principal permeable. Extenso foco de condensación ubicado en el segmento anterior del LSI con broncograma aéreo, sin evidente necrosis. Otro foco pequeño se observa en segmento anterior del LID. Bandas atelectásicas en el LSD y LM. Superficie pericardio sin alteraciones. Derrame pleural marginal derecho. Corazón de tamaño normal. Grandes vasos mediastínicos de trayecto y calibre normales. El tronco de la arteria pulmonar mide 26 mm. Ateromatosis calcificada en aorta, vasos supraaórticos y arterias coronarias. Adenopatías en el grupo IV derecho, VI y X izquierdo Esqueleto torácico sin lesiones.
Impresión: Focos de condensación bilateral de predominio izquierdo compatible con neumonia. Adenopatías mediastínicas con mayor probabilidad reactivas Ateromatosis calcificada en aorta y arterias coronarias. Se sugiere controlar.